INFORME DE TC DE TÓRAX
DESCRIPCIÓN DE HALLAZGOS: Examen técnicamente adecuado, con buena opacificación de la arteria pulmonar y sus ramas. No se observan defectos de llene en el árbol arterial pulmonar compatibles con trombos. Tronco de la arteria pulmonar de 22 mm de diámetro. Cámaras cardiacas de tamaño conservado, con relación VD/VI < 1. Leve derrame pericárdico. Grandes vasos mediastínicos sin alteraciones. Neumotórax derecho leve-moderado, con tubo de drenaje ingresando por flanco derecho con extremo distal en la pared antero-medial del ápex. Escaso enfisema subcutáneo en relación a su trayecto. Adenopatía retrocural derecha de 10 mm. No se identifican otros linfonodos mayores de 10 mm. Árbol traqueo-bronquial principal permeable. Engrosamiento septal nodular grueso difuso bilateral, asociado a extensas áreas de condensación peribroncovasculares. Condensación casi completa del LID. Material de sutura en el LM. No se observan masas pulmonares definidas. Lesión lítica parcialmente visualizada en la cabeza humeral derecha, de bordes algo escleróticos con aparente disrupción de la cortical.
IMPRESIÓN: Examen sin evidencias de tromboembolismo pulmonar. Extensa condensación en el lóbulo inferior derecho. Los hallazgos descritos en el resto del parénquima son compatibles de linfangitis carcinomatosa. Adenopatía retrocural derecha. Neumotórax derecho leve-moderado. Leve derrame pericardico. Lesión lítica en la cabeza humeral derecha, se sugiere estudiar en forma dirigida.